Informe de TC de tórax
Hallazgos: Arbol traqueobronquial principal permeable. No se observa linfonodos mediastínicos aumentados de tamaño. Cámaras cardiacas de tamaño normal. Arteria pulmonar de calibre normal. No se observa derrame pericárdico. Insuflación pulmonar adecuada. En el segmento basal lateral del lóbulo inferior derecho se observa pequeñas opacidades periféricas de carácter inespecífico. No se observa derrame pleural.